TOMOGRAFÍA COMPUTADA DE TÓRAX

HALLAZGOS:
Tráquea y bronquios permeables y de calibre normal. No se observan focos de condensación. Pequeño nódulo de 4 mm. en el segmento anterior del lóbulo inferior derecho. No se observa derrame pleural. Aorta ascendente con diámetro en el límite normal (4.0 cm). Leve dilatación del tronco de la arteria pulmonar ( 3.1 cm). Placas calcificadas en aorta y arterias coronarias. Corazón de tamaño normal. Marcapaso pectoral izquierdo con electrodo en ventrículo derecho. Cortes abdominales destaca quiste renal izquierdo de 10.7 cm. de diámetro ubicado en el polo inferior.

IMPRESIÓN:
Examen sin hallazgos sugerentes de tuberculosis pulmonar. Pequeño nódulo pulmonar derecho de aspecto tomográfico indeterminado. Ateromatosis aórtica y de arterias coronarias.